TC DE TÓRAX
ANTECEDENTES CLÍNICOS: Esofagectomía. Fístula cervical. Se compara con examen del 4 de agosto de 2019
DESCRIPCIÓN DE HALLAZGOS: Persiste la imagen de una fístula en la región cervical con signos inflamatorios en el trayecto, sin colecciones intermedias. Sonda enteral avanzada al abdomen. El estómago tunelizado de morfología conservada, presenta medio de contraste en su volumen y no hay evidencia de extravasación al mediastino o las superficies pleurales. Corazón y grandes vasos sin cambios. Vía venosa en vena cava superior. Ha disminuido significativamente derrame pleural derecho. Se han resuelto bajo parcialmente la opacidad inflamatoria en el lóbulo superior izquierdo. No han aparecido focos de condensación. Bandas atelectásicas basales, mayor en el lóbulo inferior derecho. Estructura ósea sin lesiones.